TC de tórax
Hallazgos: Tráquea y bronquios principales permeables. No se observa focos de condensación ni nódulos mayores de 4 mm. No se observa derrame pleural. Corazón de tamaño normal, sin derrame pericárdico. Vasos mediastínicos de tamaño y trayecto normal. No se observa linfonodos mediastínicos aumentados de tamaño. Esqueleto torácico sin lesiones infiltrativas.
Impresión: Examen sin hallazgos de diseminación secundaria en el tórax.